Informe de TC de tórax
ANTECEDENTES CLINICOS: Bronquiectasias por MAC? Bronquiectasias cilíndricas aisladas en el lobulo superior derecho y lobulo medio, con impactación mucosa de algunos de ellos, asociadas a opacidades centrolobulillares, con morfología de árbol en brote, compatibles con impactación mucosa de la vía aérea periférica. Pequeño nódulo de 4 mm en el segmento lateral del lobulo medio, sin variaciones. En los lóbulos inferiores se observan algunas bandas lineales, de aspecto residual . Bula de 4 cm. en el segmento lingular inferior. No se observan linfonodos mediastínicos aumentados de tamaño. Ateromatosis cálcica de la aorta y en arterias coronarias. Corazón de tamaño normal. En la estructura ósea destaca aplastamiento vertebral de vértebra dorsal sin aumento de partes blandas asociadas, secundario a osteopenia.
Impresión: Bronquiectasias cilíndricas en lóbulos superiores y lóbulo medio . Pequeño nódulo pulmonar en el lóbulo medio de aspecto indeterminado. Ateromatosis cálcica aortica y coronaria. Aplastamiento vertebral dorsal secundario a osteopenia.